Tomografía computada de tórax
Descripción de hallazgos: Sutura metalica de esternotomia. Protesis valvular aortica Tronco de Arteria pulmonar y sus ramas lobares de calibre conservado y permeables. Defecto de llene intraluminal en la arteria para el segmento apical del lóbulo superior derecho. Aorta de trayecto y calibre normales Cavidades cardíacas de tamaño conservado. Indice VD/VI menor de 1 No observo linfonodos mediastinicos aumentados de tamaño. Tráquea y bronquios principales permeables. Moderado a severo derrame pleural bilateral asociado a atelectasias pasivas de ambos lóbulos inferiores.
Impresión diagnóstica: Hallazgos compatibles con TEP de la rama para el segmento apical de lóbulo superior derecho. Moderado a severo derrame pleural bilateral asociado a atelectasia pasiva de ambos lóbulos inferiores Válvula aortica protesica.